INFORME DE TC DE TÓRAX
HALLAZGOS: Examen con artefacto de movimiento lo que limita la calidad imagen. Árbol traqueo-bronquial principal permeable. Pulmones adecuadamente insuflados, sin imágenes de condensación categóricas. Nódulo pulmonar solidode 5 mm de diámetro en el segmento basal anterior del lóbulo inferior derecho (imagen 142) no se identifican otros nódulos pulmonares mayores 5 mm de diámetro. Atelectasias lineales en ambos lóbulos inferiores. Atelectasia - condensación en banda el segmento basal lateral del lóbulo inferior izquierdo. No se identifica derrame pleural ni pericárdico Corazón de tamaño normal. Grandes vasos mediastínicos de trayecto y calibre normales. Adenopatía subcarinal de 11 mm de diámetro. No se observan otros linfonodos mediastínicos aumentados de tamaño. Tiroides aumentada de tamaño a expensas de su lóbulo derecho, el cual presenta en gran nódulo de aproximadamente 42 mm de diámetro. Sonda enteral cursando por esófago con extremo distal en cuerpo gástrico. No se identifican lesiones óseas traumáticas o destructivas.
IMPRESIÓN: Pequeño nódulo pulmonar sólido en el lóbulo inferior derecho, indeterminado. Atelectasias lineales en ambos lóbulos inferiores y atelectasia - condensación en banda en el lóbulo inferior izquierdo. Adenopatía subcarinal. Bocio tiroideo con nódulo gran nódulo tiroideo derecho.